Informe de TC de tórax
Hallazgos: Árbol tráqueo-bronquial principal permeable. Grandes vasos mediastínicos de trayecto y calibre normal. Bandas atelectásicas basales posteriores, bilaterales Nódulo pulmonar calcificado de 3 mm en segmento apical del LSD No se observa derrame pleural. No se observa linfonodos mediastínicos aumentados de tamaño. Corazón de tamaño normal. Pequeño hemangioma en el cuerpo vertebral de D11.
Impresión: Sin evidencias de diseminación intratoracica de su enfermedad de base.